Tomografía computada de tórax

Descripción de hallazgos:
Adecuada opacificación de la arteria pulmonar hasta sus ramas segmentarias, sin identificarse defectos de llene. Tronco pulmonar mide 26 mm. Corazón de tamaño normal, con relación VD/VI conservada. Pericardio fino, sin derrame. Aorta de trayecto y calibre normal. Tráquea y bronquios principales permeables. Engrosamiento bronquial difuso. Condensaciones múltiples de todos los lóbulos pulmonares, algunas con morfología redondeada, de distribución predominantemente periférica y mayores hacia el aspecto posterior de ambos campos. Superficies pleurales sin alteraciones. Adenopatías hiliares bilaterales de 12 mm. Resto de linfonodos mediastínicos de tamaño conservado. Esqueleto torácico sin lesiones traumáticas ni destructivas.

Impresión:
Sin evidencia de tromboembolismo pulmonar. Neumonía multifocal con patrón sugerente de COVID-19.